Informe de TC de tórax

Hallazgos:
Árbol traqueo-bronquial principal permeable. Persisten los nódulos descritos en examen previo, sin cambios. Estos son nódulo cisural de 5 mm en el segmento basal anterior del lóbulo inferior derecho (imagen 198). Dos nódulos en vidrio esmerilado izquierdos de 6 mm, en el segmento apicoposterior del lóbulo superior (imagen 84) y el otro en el segmento basal lateral del lóbulo inferior (imagen 182) y el nódulo sólido de 4 mm en el segmento basal anteromedial del lóbulo inferior izquierdo (imagen 241). La opacidad en vidrio esmerilado del lóbulo superior derecho se ha resuelto. No han aparecido nuevos nódulos pulmonares. Superficies pleurales y pericardio sin alteraciones. Corazón de tamaño normal. Grandes vasos mediastínicos de calibre normales. No se observa linfonodos mediastínicos aumentados de tamaño. Esqueleto torácico sin lesiones infiltrativas ni traumáticas. La fractura del sector costal izquierdo presenta remodelación madura.

Impresión:
Control de nódulos pulmonares bilaterales, sin cambios. Se sugiere controlar.